Descripción de hallazgos: Aorta torácica de calibre y trayecto conservados en todos sus segmentos. Extensa ateromatosis con placas irregulares, algunas de ellas calcificadas, que presentan focos de ulceración, en particular hacia el aspecto inferior del arco aórtico y los segmentos más distales de la aorta descendente. Escasas placas calcificadas en vasos supraaórticos. Medidas de la aorta: Segmento Medida (mm) Anillo valvular aórtico 27,5 x 19,6 Porción sinusal 37,5 Unión sino-tubular 29 Aorta ascendente proximal 32,1 Aorta ascendente distal 31,8 Istmo 26 Aorta descendente 24,7 Tronco de la arteria pulmonar de 24,4 mm de diámetro. Corazón levemente aumentado de tamaño. No se observa derrame pericárdico. Calcificaciones coronarias. Árbol traqueo-bronquial principal permeable. Parénquima pulmonar sin imágenes de condensación. Nódulos pulmonares de 3 y 4 mm en el segmento superior y segmento basal posterior del LID (imagen 124 y 185 respectivamente), y de 3 mm en el segmento anterior del LSD (imagen 78). Banda atelectásica subsegmentaria basal izquierda Áreas de leve enfisema y quistes pulmonares de pared fina bilaterales. Esqueleto torácico sin lesiones óseas destructivas.
Impresión diagnóstica: Extensa ateromatosis mixta aortica y de sus ramas coronarias y subclavia izquierda, con algunas placas ulceradas a nivel del arco aórtico y aorta descendente. Leve cardiomegalia. Nódulos pulmonares derecho de aspecto indeterminado Leve enfisema pulmonar bilateral.